Tomografía computada de tórax
Hallazgos: Árbol tráqueo-bronquial principal permeable. Pulmones adecuadamente insuflados. Se observan tenues áreas con aumento de atenuación en vidrio esmerilado, de predominio subpleural en ambos lóbulos inferiores, algo mayor a izquierda. No se observan focos de condensación. Superficies pleurales y pericardio sin alteraciones. Corazón de tamaño normal. Calcificaciones del aparato valvular aórtico y anillo de la válvula mitral. Grandes vasos mediastínicos de calibre y trayecto normales. Algunas calcificaciones lineales en la pared la aorta ascendente. Calcificaciones en el cayado y aorta descendente. Calcificaciones en arterias coronarias. No se observan linfonodos mediastínicos aumentados de tamaño. Esqueleto torácico con múltiples sitios de espondilosis, sin observar lesiones destructivas. De manera incidental se observan calcificaciones en el tronco celíaco y en la raíz de la arteria mesentérica superior. Nódulo tiroideo izquierdo calcificado de 2,9 cm. Nódulo cutáneo en pared anterior derecha, de baja densidad con aspecto de un quiste.
Impresión: Múltiples focos de atenuación en vidrio esmerilado basal bilateral, posiblemente de origen inflamatorio. Calcificaciones de la válvula aórtica y mitral. Ateromatosis aórtica y coronaria.